INFORME DE TC DE TÓRAX

ANTECEDENTES CLÍNICOS:
Sepsis foco abdominal, inmunosupresión, shock séptico. Se compara con tomografía del 24 de enero de 2018.

DESCRIPCIÓN DE HALLAZGOS:
Artefacto por movimiento respiratorio, que degrada la calidad imagen. Vía aérea principal permeable. Tubo traqueal a 24 mm de la carina. Leve disminución de tamaño de las atelectasias parciales de los lóbulos inferiores. Persiste patrón micronodular pulmonar bilateral de distribución miliar, aunque con discreta menor profusión de los nódulos. Derrame pleural bilateral leve. Grandes vasos mediastínicos permeables y de calibre conservado. Corazón de tamaño normal, no se observa derrame pericárdico. Linfonodos mediastínicos de tamaño normal. Catéteres centrales bilaterales con extremos en vena cava superior. Sonda enteral avanzada a abdomen. No se observa lesiones óseas infiltrativas.